Tomografía computada de tórax
Descripción de hallazgos: Se logra adecuada opacificación de arteria pulmonar y sus ramas segmentarias. No se observan defectos de llene luminales sugerentes de trombo. Arteria pulmonar de calibre normal a nivel de la bifurcación. Cámaras cardiacas de tamaño normal, sin desviación septal, con relación VD/VI menor a 1. Calcificaciones planos valvulares. No se observa derrame pleural. Grandes vasos mediastínicos de calibre norma, con placas de ateroma calcificadas. Árbol tráqueo-bronquial principal permeable. Pulmones bien insuflados, sin imágenes de condensación. Opacidades lineales basal derecha de aspecto atelectásico. No se observa derrame pleural ni neumotórax. No se observa linfonodos mediastínicos aumentados de tamaño. Hernia hiatal con ascenso de todo el fondo gástrico a la cavidad torácica. Imágenes hipodensas en el lóbulo tiroideo derecho, de hasta 7 mm. Acuñamiento del cuerpo vertebral T11, sin alteración del canal raquídeo.
Impresión diagnóstica: Examen sin evidencias de tromboembolismo pulmonar. Atelectasia subsegmentaria basal derecha. Hernia hiatal por deslizamiento. Fractura por aplastamiento de cuerpo vertebral T11. Ateromatosis calcica de la aorta. Nodulo tiroideo derecho que se sugiere caracterizar con ecografia.